TC de tórax

Hallazgos:
Tráquea y bronquios principales permeables. Parénquima pulmonar presenta pequeñas opacidades nodulares mal definidas de disposición centrolobulillar en lóbulos superiores, que ya estaban descritas en examen previo. Nódulo subsólido de 4 mm en el lóbulo superior izquierdo (imagen 77) y otro de 2mm en el lóbulo inferior derecho (imagen145), sin cambios respecto a estudio previo. No se observan linfonodos aumentados de tamaño. Superficies pleurales sin derrame ni engrosamiento. Grandes vasos mediastínicos de calibre y trayecto normal. Corazón de tamaño normal. Esqueleto sin lesiones óseas

Impresión diagnóstica:
Control de nódulos subsólidos sin cambios respecto a estudio previo. Signos sugerentes de bronquiolitis respiratoria.